Hallazgos:
Examen técnicamente adecuado, con correcta opacificación debe la arteria pulmonar y sus ramas. Tubo traqueal con extremo distal a 43 mm de la carina. Sonda enteral con extremo distal en estómago. Se identifica un defecto de llene central en la arteria segmentaria para el segmento anterior del lóbulo superior derecho. En resumen árbol bronquial no presenta defectos de lleno que sugieran trombos. Tronco de la arteria pulmonar de 25 mm de diámetro. Cámaras cardiacas de tamaño conservado, con relación VD/VI < 1. Grandes vasos mediastínicos sin alteraciones. No se observan linfonodos mediastínicos aumentados de tamaño. Superficies pleurales y pericardio sin alteraciones. Árbol traqueo-bronquial principal permeable. Opacidades en vidrio esmerilado y focos de condensación de distribución periférica y morfologia redondeada, asociados a áreas de empedrado, que comprometen todo los lóbulos pulmonares de predominio en los lóbulos inferiores con mayor compromiso del parénquima pulmonar en comparación estudio previo. Esqueleto torácico sin lesiones.

Impresión diagnóstica:
Tromboembolismo pulmonar agudo de una rama segmentaria del lóbulo superior derecho. Neumonía multifocal con patrón sugerente de COVID, con mayor compromiso que en estudio previo.